Descripción de hallazgos: Se obtiene adecuado contraste de arteria pulmonar y sus ramas segmentarias. No se identifican defectos de llene sugerentes de émbolos. Grandes vasos mediastínicos de trayecto normal. Tronco de arteria pulmonar dilatado hasta 40 mm, sin variaciones. Corazón de tamaño normal. Relacion VD/VI menor a 1, sin desviación del septo. Árbol tráqueo-bronquial principal permeable. Calcificaciones de traquea y bronquios principales. Focos de condensación bibasales, de predominio en lóbulo inferior derecho, que respeta segmentos anterior y medial. No se observa derrame pleural. No se observa linfonodos mediastínicos aumentados de tamaño. Calcificaciones parietales del arco aórtico y aorta descendente. Escoliosis severa.
Impresión: Signos de hipertensión pulmonar. Focos de condensación bibasales. Los diagnósticos diferenciales principales incluyen neumonía v/s atelectasia. Ateromatosis calcica de aorta.